TC de tórax

Hallazgos:
Adecuado contraste de arteria pulmonar en ramas principales. No se observan defectos de llene sugerentes de trombos. Tronco de la arteria pulmonar de calibre normal, mide aproximadamente 22 mm. Corazón de tamaño conservado, con una relación VD-VI menor de 1. Calcificaciones en arterias coronarias. Aorta torácica de calibre conservado, con placas de ateroma mixtas parietales y en troncos supraaórticos, algunas de superficie irregular en el istmo y en aorta descendente torácica. Linfonodos mediastínicos de tamaño conservado. Vía aérea principal permeable. No se observan focos de condensación. Ascenso del hemidiafragma derecho. Fenómenos atelectásicos en los lóbulos inferiores. Banda parenquimatosa densa en el lóbulo superior derecho de aspecto residual. Múltiples nódulos pulmonares sólidos bilaterales, compatible con implantes secundarios, que no han variado significativamente en tamaño ni en número respecto a estudio previo. Tenue patrón de atenuación en mosaico pulmonar bilateral, con menor número de estructuras vasculares en las zonas hipodensas. No se observa neumotórax ni derrame pleural. Leve dilatación de la vena yugular interna izquierda, que impresiona con contenido heterogéneo. Reservorio en pared torácica anterior izquierda con catéter con extremo en vena braquiocefálica izquierda, la que se encuentra disminuida de calibre. Puente óseo entre 5ª y 6º arco costales derechos. Pequeñas imágenes nodulares hipodensas tiroideas bilaterales. Leve engrosamiento de las paredes bronquiales.

Impresión:
Examen sin evidencia de tromboembolia pulmonar. Ateromatosis aórtica, de tronco supraaórtico y de arterias coronarias, con placas de superficie irregular en aorta descendente. Nódulos pulmonares bilaterales, compatibles con implantes secundarios, sin cambios. Algunos signos de enfermedad de la vía aérea y bronquiolitis constrictiva. Signos de trombosis venosa braquiocefálica izquierda crónica. Los hallazgos descritos en vena yugular interna izquierda pudieran estar en contexto de trombosis, se sugiere caracterizar con ultrasonido.